Informe de TC de tórax
Descripción de hallazgos: Tráquea y bronquios principales permeables. Tubo traqueal con extremo a 1,3 cm de la carina. Condensación y atelectasia de los lóbulos inferiores . Condensación del segmento posterior del lóbulo superior derecho. Moderado derrame pleural bilateral mayor a derecha. No se observa neumotórax. Tronco de la arteria pulmonar de calibre normal. Aorta permeable y de calibre conservado con algunas placas de ateroma parietales parcialmente calcificadas. Catéter venoso subclavio derecho con extremo en vena cava superior. Corazón de tamaño normal. Calcificaciones en arterias coronarias. Linfonodos mediastínicos de tamaño normal. Sonda enteral con extremo infradiafragmático. Aumento de tamaño de la glándula tiroides, con una imagen nodular hipodensa de 15 mm en el lóbulo derecho.
Impresión diagnóstica: Condensación y atelectasia global de ambos lóbulos inferiores. Condensación del segmento posterior del lóbulo superior derecho. Extenso derrame pleural bilateral mayor a derecha. Ateromatosis cálcica aórtica y de arterias coronarias.